Informe de TC de tórax

Antecedentes:
Eritrodermia en estudio, descartar síndrome linfoproliferativo.

Descripción de hallazgos:
Pulmones sin imágenes de condensación. Nódulo sólido de 5 mm en el segmento lateral del lóbulo medio (imagen 158, serie 1). Vía aérea principal permeable. No se identifica derrame pleural ni neumotórax. Grandes vasos del mediastino permeables y de calibre conservado. Escasas placas de ateroma hipodensas en la aorta descendente. Corazón aumentado de tamaño, con crecimiento de los ventrículos. Calcificación puntiforme en el septo interauricular, inespecífica. No se observa derrame pericárdico. Linfonodos mediastínicos e hiliares de tamaño normal. Aumento de tamaño de linfonodos axilares bilaterales, alcanzando hasta 32 mm a izquierda. Esqueleto torácico sin lesiones traumáticas o infiltrativas.

Impresión diagnóstica:
Adenopatías axilares. Pequeño nódulo pulmonar del lóbulo medio, de naturaleza indeterminada. Dilatación biventricular.